Tomografía computada de tórax

Hallazgos:
Tráquea y bronquios de calibre normal, permeable. Nódulo de 4 mm subpleural en língula (imagen 219). No se identifican otras lesiones nodulares pulmonares ni áreas de condensación. Leve enfisema pulmonar paraseptal. Espacios pleurales libres. Corazón de tamaño normal. Arteria pulmonar de calibre normal. Aorta de calibre y trayecto normales. No se identifica adenopatías mediastínicas ni axilares. No se identifica lesiones óseas destructivas.

Impresión:
Pequeño nódulo indeterminado en lingula.